Tomografía computada de tórax
Antecedentes: Obs tromboembolismo pulmonar.
Hallazgos: En el territorio vascular pulmonar no se observan defectos de llene que sugieran tromboembolismo. El tronco de la arteria pulmonar es de calibre normal, mide 19 mm. Corazón de tamaño normal. La relación VD - VI es menor de 1. No se observan linfonodos hiliares o mediastínicos aumentados de tamaño. Ganglio paracardíaco de 8 mm. Tráquea y bronquios permeables, de calibre conservado. Parénquima pulmonar sin focos de condensación ni nódulos sospechosos. Superficies pleurales normales. No se identifican lesiones óseas.
Impresión diagnóstica: Examen sin hallazgos sugerentes de tromboembolismo pulmonar. Adenopatía paracardíaca.